Informe de TC de tórax
Descripción de hallazgos: Árbol tráqueo-bronquial principal permeable. Grandes vasos mediastínicos de trayecto y calibre normal. Placas de ateroma en aorta y arterias coronarias. Pulmones sin imágenes de condensación. Atelectasia subsegmentaria basal izquierda. Ha desaparecido el nódulo semisólido visualizado en el segmento lingular superior. No se observa derrame pleural. No se observan linfonodos mediastínicos aumentados de tamaño. Linfonodos hiliares izquierdos calcificados. Corazón de tamaño normal. Marcapaso bicameral con electrodos en aurícula y ápex ventricular derechos.
Impresión: Desaparición de nódulo semisólido del lóbulo superior izquierdo. Ateromatosis de aorta y coronarias.